Descripción de hallazgos: Árbol traqueo-bronquial principal permeable. Pulmones sin imágenes de condensación ni nódulos sospechosos. Tenues áreas de aumento de la densidad parenquimatosa del aspecto posterior de ambos lóbulos inferiores, que impresionan por decúbito. Opacidad nodular de 4 mm en el segmento basal posterior izquierdo, de morfología poligonal que puede corresponder a un linfonodo intrapulmonar. Superficies pleurales y pericardio sin alteraciones. Corazón de tamaño normal. Grandes vasos mediastínicos de trayecto y calibre normales. Calcificaciones parietales en el arco aórtico. No se observan linfonodos mediastínicos aumentados de tamaño. Leves cambios degenerativos en columna dorsal. Esqueleto torácico sin lesiones agresivas.
Impresión diagnóstica: Examen sin evidencia de neumonía multifocal. Ateromatosis aórtica.